Tomografía computada de tórax
Descripción de hallazgos: Neumonía multilobar, espondilodiscitis. Hallazgos. Vía aérea principal permeable. Ascenso de la cúpula frénica izquierda. No se observa focos de condensación. Atelectasias segmentarias bibasales. No se observa nódulos de carácter sospechoso ni derrame pleural. Grandes vasos mediastínicos permeables y de calibre normal. Corazón de tamaño normal, no se observa derrame pericárdico. Calcificación en el anillo mitral. Pequeñas adenopatías paracardíacas derechas de hasta 7 mm. Discreto engrosamiento de la pared del esófago distal. No se observan lesiones óseas de carácter agresivo. Secuelas de fracturas costales bilaterales. Signos de daño hepático crónico asociado a hipertensión portal.
Impresión: Atelectasias bibasales. Ascenso diafragmático izquierdo.